Tomografía computada de tórax

Hallazgos:
Árbol traqueo bronquial principal permeable. Nódulo de 3 mm de diámetro en el segmento basal lateral del lóbulo inferior derecho. Nódulo de 3 mm de diámetro en el segmento basal anterior del lóbulo inferior derecho. No se observa linfonodos mediastínicos aumentados de tamaño. Cámaras cardíacas de tamaño normal. Nodulo con densidad de partes blandas de 12 mm en epigastrio a nivel de la línea blanca. Grandes vasos mediastínicos sin alteraciones, salvo una placa calcificada aislada en el arco aórtico.

Impresión diagnóstica:
Pequeños nódulos pulmonares de naturaleza indeterminada. Ateromatosis cálcica aórtica. Nodulo de partes blandas en epigastrio a nivel de la linea blanca,